Tomografía computada de tórax
Hallazgos: Artefacto de movimiento respiratorio y adquisición en espiración. Vía aérea principal permeable. No se observa focos de condensación ni nódulos pulmonares sospechosos. Superficie pleural lisa, sin derrame. Grandes vasos mediastínicos permeables y de calibre conservado. Catéter derecho con extremo distal en la unión cavo-atrial. Placas de ateroma calcificadas parietales aórticas. Troncos supraaórticos elongados. Corazón de tamaño normal, no se observa derrame pericárdico. No se identifica adenopatías. Aumento de densidad de las partes blandas de la línea media de unión dorsolumbar, con algunas burbujas de gas en el plano muscular, posiblemente cambios secundarios a punción. No se observa lesiones óseas infiltrativas. Leve disminución de altura del cuerpo vertebral L1. Secuelas traumáticas costales izquierdas.
Impresión: Ateromatosis aórtica.